TC DE TÓRAX
HALLAZGOS: Contraste adecuado de la arteria pulmonar y sus ramas, no se observaron defectos de llenado que sugieran trombos. Tronco de la arteria pulmonar de calibre normal. Corazón de tamaño normal. Leve derrame pericárdico. Dilatación de la raíz aórtica, placas de ateroma parietales aórticas. No se observaron adenopatías. Derrame pleural derecho leve e izquierdo moderado, con densidad de agua y sin signos de organización. Vía aérea principal permeable. Leve dilatación bronquial cilíndrica bibasal. Se ha resuelto la opacidad nodular y los nodulillos centrolobulillares del lóbulo superior derecho, en su lugar se observa una bronquiectasia varicosa aislada. Atelectasia parcial del lóbulo inferior izquierdo. Sin lesiones óseas de carácter agresivo. Reservorio de quimioterapia subcutáneo en región pectoral derecha, con extremo de catéter en vena cava superior.
IMPRESIÓN: Sin evidencias de tromboembolismo pulmonar. Resolución de los nódulos del lóbulo superior derecho. Derrame pleural bilateral mayor a izquierda. Leve derrame pericárdico Resto del examen sin cambios significativos.